HALLAZGOS:
La imagen de hematoma en relación a úlceras penetrantes de la aorta descendente proximal ha experimentado discreto aumento de espesor en algunas zonas, el mayor cambio experimentado es de 0.9 a 1.6 cm. En varias sectores sin embargo, permanece de igual espesor e incluso en algunas zonas ha disminuido discretamente. En el pulmón izquierdo ha aparecido un extenso foco de condensación en el lóbulo inferior izquierdo. En el lóbulo superior se observan pequeños focos de menor tamaño y varias imágenes centrolobulillares algunas de ellas con configuración en árbol en brote. El árbol bronquial se observa permeable, salvo el bronquio del segmento superior del lóbulo inferior izquierdo que se aprecia ocluido, aparentemente por compresión por el hematoma de la pared torácica. El pulmón derecho no presenta alteraciones significativas, salvo una imagen de condensación en el lóbulo medio y algunas bandas atelectásicas en el lóbulo inferior. Derrame pleural laminar a izquierda. Cámaras cardíacas sin cambios.

IMPRESIÓN:
Hematoma de la pared de aorta descendente proximal, secundaria a úlcera penetrante, con cambios poco significativos en relación a control previo. Extenso foco de condensación en el pulmón izquierdo con densidades centrolobulillares que sugieren un cuadro de naturaleza infecciosa.